Tomografía computada de tórax
Hallazgos: Se logra adecuado contraste a nivel de arteria pulmonar y ramas segmentarias. No se observan defectos de llene sugerentes de trombos. Arteria pulmonar a nivel de la bifurcación de calibre normal. Cámaras cardiacas de tamaño normal, sin desviación de septo y con relación VD/VI menor a 1. leve engrosamiento no calcificado del pericardio hacia anterior, de 2 mm. Árbol tráqueo-bronquial principal permeable. Aorta toracica de calibre y trayecto normal, sin alteraciones parietales. Pulmones bien insuflados, sin imágenes de condensación ni nódulos. Finas bandas atelectásicas bibasales. No se observa derrame pleural. No se observa linfonodos mediastínicos aumentados de tamaño. Sonda enteral avanzada por esófago.
Impresión: Examen negativo para tromboembolismo pulmonar. Leve engrosamiento pericardico.